Tomografía computada de tórax

Descripción de hallazgos:
Árbol tráqueo-bronquial principal permeable. No se observa focos de condensación ni nódulos pulmonares mayores de 4 mm. Tenue patrón de atenuación en mosaico pulmonar bilateral principalmente en las bases, inespecífico. Corazón de tamaño normal. No se observa derrame pleural. Pericardio sin alteraciones. Grandes vasos mediastínicos de calibre y trayecto normales. No se observa linfonodos mediastínicos aumentados de tamaño. Lesión lítica del cuerpo vertebral de T9, con aspecto de hemangioma. No se observa otras lesiones óseas traumáticas ni destructivas en el esqueleto torácico.

Impresión:
Estudio sin hallazgos de significado patológico.